TOMOGRAFÍA COMPUTADA DE TÓRAX

HALLAZGOS:
Vía aérea principal permeable. No se observa foco de condensación ni nódulos pulmonares sospechosos. No se observa derrame pleural. Grandes vasos mediastínicos de calibre conservado, con placas de ateromas calcificadas aórticas y en troncos supraaórticos. Corazón de tamaño conservado. Linfonodos mediastínicos de tamaño normal.

IMPRESIÓN:
Ateromatosis cálcica aórtica y de troncos supraaórticos.